Informe de TC de tórax

Hallazgos:
Ascenso gástrico posterior con esófago-gastro-anastomosis a nivel del tercio superior del tórax, con estómago ascendido distendido, sin engrosamientos parietales evidentes. Árbol traqueo-bronquial principal permeable. Ha desaparecido la imagen nodular endoluminal visible en tomografía previa. Parénquima pulmonar sin imágenes de condensación ni nódulos. Grandes vasos mediastinicos de calibre normal. Como variante anatómica se observa arteria subclavia derecha aberrante con trayecto retroesofágico. Adenopatía paraesofágica de 10 mm, sin cambios respecto a examen previo. Corazón de tamaño normal. Superficies pleural y pericardica de aspecto conservado. No se observa derrame pleural. Esqueleto torácico sin alteraciones. Nódulo hipodenso en el lóbulo tiroideo izquierdo de 9mm, sin cambios respecto a examen previo.

Impresión diagnóstica:
Ascenso gástrico posterior con esófago-gastro anastomosis. Adenopatía para esofágica, sin cambios respecto a exámenes previos. Nódulo tiroídeo izquierdo, sin cambios respecto a exámenes previos. Desaparición de la imagen nodular del lumen traqueal, por lo que posiblemente correspondía a acúmulo de secreciones.